TC de tórax

Hallazgos:
Alambres de esternotomia. Árbol tráqueo-bronquial principal permeable. El tracto de salida del VD se observa traccionado hacia la zona de la esternotomía, de modo que el espacio que lo separa del borde posterior del esternón es de solo 4 mm. En ambos vértices pulmonares se identifican granulomas calcificados asociados a la presencia de cicatrices fibrosas retractiles. No se observa derrame pleural. No se observa linfonodos mediastínicos aumentados de tamaño. Corazón de tamaño normal. Prótesis válvula mitral.